TC de tórax

Hallazgos:
Se obtuvo representación adecuada del tronco y la ramas de la arteria pulmonar con la inyección de contraste endovenoso. El tronco de la arteria pulmonar tiene un calibre de 29 mm y se ve permeable al igual que las ramas intra pulmonares. Aorta ascendente levemente dilatada hasta 4 cm sin evidencias de disección ni hematoma mural. No hay derrame pericárdico. Derrame pleural izquierdo de leve cuantía, no evidente en TC previo. Numerosos nódulos pulmonares bilaterales de distintos tamaños, compatibles con implantes secundarios. No han variado respecto a estudio previo.

Impresión:
Sin evidencias de tromboembolismo pulmonar actual. Leve derrame pleural izquierdo, no evidente en estudio previo. Dilatación de aorta ascendente. Enfermedad neoplásica diseminada.